HALLAZGOS:
Vía aérea principal permeable. Moderado enfisema centro - lobulillar y paraseptal, de predominio en lóbulos superiores. Pequeños nodulos pulmonares calcificados, sin cambios. Superficies pleurales y pericárdicas sin alteraciones. No se observa derrame pleural Corazón de tamaño normal. Grandes vasos mediastínicos de calibre y trayecto normal. Se observan algunos linfonodos mediastínicos, ninguno de ellos de más de 10 mm de diámetro menor. Esqueleto torácico sin lesiones destructivas. Cambios degenerativos a nivel de los cuerpos vertebrales de segmentos torácicos.

IMPRESIÓN:
Moderado enfisema de predominio centro - lobulillar. Nódulos pulmonares calcificados de aspecto benigno.